Tomografía computada de tórax

Hallazgos:
Tráquea y bronquios principales permeables. Leve engrosamiento bronquial perihiliar. Han aparecido dos nódulos sólidos en el segmento basal lateral (imagen 169 y 161) y otro basal posterior (imagen 151) del lóbulo inferior izquierdo. Este último mide 10 mm en su eje mayor. Persiste de similar tamaño el nódulo pulmonar sólido en el segmento basal posterior del lóbulo inferior derecho, de aspecto benigno. Atelectasias subsegmentarias del segmento basal posterior y basal lateral del lóbulo inferior izquierdo. Pleura y pericardio sin alteraciones. Grandes vasos mediastínicos de trayecto y calibre normales. Mínima ateromatosis aórtica. Corazón de tamaño normal. No se han hecho evidentes linfonodos mediastínicos ni hiliares aumentados de tamaño. Esqueleto torácico sin lesiones traumáticas ni infiltrativas evidentes. Pequeña hernia hiatal por deslizamiento.

Impresión:
Aparición de tres nódulos pulmonares en el LII inespecíficos, que podrían estar en contexto de un compromiso pulmonar de su enfermedad.